INFORME DE TC DE TÓRAX
DESCRIPCIÓN DE HALLAZGOS: En el territorio vascular pulmonar no se observan defectos de llene que sugieran tromboembolismo. El tronco en la arteria pulmonar principal mide 30 mm. Corazón de tamaño normal. La relación ventrículo derecho-ventrículo izquierdo es menor de uno. Discreta cantidad de líquido pericárdico. Aorta torácica de calibre conservado. Tráquea y bronquios permeables, de calibre normal. Derrame pleural bilateral, simétrico, con densidad en rango líquido. Condensación atelectásica en ambos lóbulos inferiores asociado al derrame.
IMPRESIÓN: Examen negativo para tromboembolismo pulmonar. Derrame pleural bilateral leve a moderado. Condensación atelectásica en los lóbulos inferiores asociado al derrame.